TC de tórax

Hallazgos:
Examen técnicamente adecuado, con buena opacificación de la arteria pulmonar y sus ramas. No se observan defectos de llene en el árbol arterial pulmonar compatibles con trombos. Tronco de la arteria pulmonar de 19 mm de diámetro. Cámaras cardiacas de tamaño conservado, con relación VD/VI < 1. Grandes vasos mediastínicos de calibre y trayecto normales, con placas de ateromas calcificadas en el arco aórtico. No se observan linfonodos mediastínicos aumentados de tamaño. Superficies pleurales y pericardio sin alteraciones. Árbol traqueo-bronquial principal permeable. No se observan imágenes de condensación ni nódulos pulmonares de carácter sospechoso. Múltiples lesiones osteolíticas y escleróticas de carácter agresivo, mal delimitadas, que compromete el esternón y los cuerpos vertebrales dorsales bajos, predominantemente entre T6 y T10, con marcada disminución de altura de este último. Adenopatías axilares derechas de hasta 22 mm. Múltiples nódulos mamarios derechos de hasta 11 mm.

Impresión:
Examen sin evidencias de tromboembolismo pulmonar. Nódulos mamarios derechos , asociado a adenopatías axilares ipsilaterales y lesiones osteolíticas esternales y en columna dorsal, sugerentes de implantes secundarios.